Tomografía computada de tórax
Descripción de hallazgos: Árbol traqueo-bronquial principal permeable. No se observa foco de condensación ni nódulos sospechosos. Bandas atelectásicas subsegmentarias bibasales. No se observa derrame pleural ni pericárdico. Corazón de tamaño normal. Grandes vasos mediastínicos de trayecto y calibre normales. Ateromatosis coronaria, en aorta y en vasos supra aórticos. No se observan linfonodos mediastínicos mayores de 10 mm. Algunos linfonodos mediastínicos e hiliares calcificados. En el esqueleto torácico no se observan lesiones óseas destructivas. Cambios degenerativos en la columna dorsal. Pequeño nódulos tiroideos.
Impresión: Ateromatosis aórtica, de vasos supraaórticos y coronarias. Nódulos tiroideos.